Informe de TC de tórax

Hallazgos:
Árbol traqueobronquial principal permeable, con cánula de traqueostomía bien situada. Engrosamiento bronquial bilateral. No se observa focos de condensación. Persisten sin cambios los nódulos pulmonares bilaterales menores de 4 mm, como p.ej. el ubicado en segmento apicoposterior de lóbulo superior izquierdo (imagen 105) y el ubicado en segmento anterior de lóbulo superior derecho (imagen 130). Engrosamiento intersticial periférico bilateral, predominantemente hacia las bases, inespecífico. Bandas atelectásicas bibasales. No se observa derrame pleural ni pericárdico. Corazón de tamaño normal. Marcapasos en pared torácica superior izquierda con extremo distal de electrodos en orejuela derecha y tercio apical del ventrículo derecho. Aorta ascendente y raíz aórtica dilatadas hasta 43 mm, sin cambios significativos. Ateromatosis aórtica. Resto de los grandes vasos mediastínicos de calibre conservado. No han aparecido linfonodos mediastínicos mayores de 10 mm. En el esqueleto torácico no se observan lesiones óseas destructivas. Cambios degenerativos dorsales. Vesícula con cálculo de 7 mm.

Impresión:
Estabilidad de los pequeños nódulos pulmonares bilaterales, indeterminados. Ateromatosis y leve dilatación aortica, sin cambios. Colecistolitiasis.